Informe de TC de tórax
Hallazgos: Vía aérea principal permeable. No se observa imágenes de condensación. Nódulo pulmonar de 6 mm paracisural derecho (imagen 157), con aspecto de linfonodo intrapulmonar. Nódulo sólido de 7 mm en el segmento basal posterior del lóbulo inferior izquierdo (imagen 236). Grandes vasos mediastínicos de calibre y trayecto normales. Pericardio y superficies pleurales sin alteraciones. Corazón de tamaño normal. No se observa adenopatías mediastínicas. Esqueleto torácico sin lesiones de aspecto infiltrativo evidentes.
Impresión: Nódulo pulmonar del lóbulo inferior izquierdo, de naturaleza indeterminada.